TC de tórax
Hallazgos: Examen técnicamente adecuado, con buena opacificación de la arteria pulmonar y sus ramas. Defectos de llene en compatibles con trombos de las ramas de la arteria pulmonar para los segmentos lateral del lóbulo medio, lateral del lóbulo inferior izquierdo y para la língula. Tronco de la arteria pulmonar de 31 mm de diámetro. Cámaras cardiacas con relación VD/VI < 1. Grandes vasos mediastínicos sin alteraciones. No se observan linfonodos mediastínicos aumentados de tamaño. Superficies pleurales y pericardio sin alteraciones. Árbol traqueo-bronquial principal permeable. Pulmones adecuadamente insuflados, sin imágenes de condensación ni nódulos mayores de 4 mm. Esqueleto torácico sin lesiones traumáticas ni infiltrativas evidentes. Lesión de estirpe lipomatosa en el plano subcutáneo del dorso derecho, mide 39 mm.
Impresión diagnóstica: Tromboembolismo pulmonar bilateral segmentario, sin signos de sobrecarga del VD. Leve aumento de diámetro de la arteria, lo que puede traducir hipertensión pulmonar. Lesión de estirpe lipomatosa en el plano subcutáneo del dorso derecho